Tomografía computada de tórax
Descripción de hallazgos: Vía aérea principal permeable. Derrame pleural bilateral moderado, con densidad de liquido, a izquierda con algunos contornos convexos en el lóbulo superior Atelectasia de gran parte de los lóbulos inferiores y del segmento posterior del lóbulo superior derecho. No se observa neumotórax. Aumento difuso de tamaño de la glándula tiroides. Menor calibre de las venas braquiocefálicas y colaterales venosas en la pared torácica a derecha. Vasos mediastínicos permeables. Corazón de tamaño normal, no se observa derrame pericárdico. Catéter central izquierdo con extremo distal en vena cava superior. No se observaron adenopatías, linfonodo calcificado paratraqueal inferior derecho. Imágenes hiperdensas en el tercio medio del esófago, inespecíficas. Alteración de la densidad ósea difusa, en contexto de nefropatía crónica.
Impresión: Derrame pleural bilateral moderado, a izquierda con signos de loculación. Ateromatosis aórtica. Bocio difuso.